Informe de TC de tórax

Descripción de hallazgos:
Tráquea y bronquios de calibre normal, permeables. Persisten nódulos aplanados subpleurales de 9 mm en lóbulo inferior izquierdo y en lóbulo medio de 6 mm, sin cambios, que probablemente correspondan a linfonodos. No se han agregado nuevas lesiones nodulares pulmonares ni áreas de condensación. Superficies pleurales lisas. Corazón de tamaño normal. Arteria pulmonar dilatada, sin variación (32mm). Aorta de calibre y trayecto normales. Menor calibre de la vena interna izquierda, con finas colaterales en la pared torácica, posiblemente por trombosis crónica. No se identifica adenopatías mediastínicas ni axilares. No se han agregado lesiones óseas destructivas.

Impresión diagnóstica:
Nódulos pulmonares bilaterales estables. Resto sin variaciones que consignar.